Hallazgos: Traquea y bronquios principales permeables y de calibre normal. No se observan focos de condensación ni nódulos pulmonares. No se observa derrame pleural. Grandes vasos de configuración y calibre conservados. En el territorio vascular pulmonar no se observan defectos de llene que sugieran tromboembolismo. Las arterias pulmonares y el tronco de la arteria pulmonar se observan de calibre normal. No se observa sobrecarga del ventrículo derecho. No hay signos de derrame pericárdico. Arterias bronquiales normales. Linfonodo mediastínico calcificado. Aumento difuso de tamaño de la glándula tiroides.
Impresión: Examen sin hallazgos sugerentes de tromboembolismo pulmonar. Bocio.